TC DE TÓRAX
HALLAZGOS: Examen técnicamente adecuado, con buena opacificación del tronco pulmonar y sus ramas principales. No se identifican defectos de lleno en el árbol arterial pulmonar sugerente de trombos. Tubo endotraqueal en posición baja, a 4 mm de la carina. Árbol traqueo-bronquial principal permeable. Contenido hidroaéreo en bronquio fuente derecho y ramas principales. Han aparecido múltiples opacidades parcheadas en vidrio esmerilado en lóbulo medio e inferior derecho, no visibles en estudio previo, sugerentes de focos de hemorragia alveolar. Persisten las atelectasias cicatriciales en los lóbulos superiores, língula y segmento superior del LID y basal anteromedial del LII, con bronquiectasias y calcificaciones gruesas. Bronquiectasias bilaterales cilíndricas y quísticas de predominio lóbulo medio y segmento superior de lóbulos inferiores, con nódulos calcificados endobronquiales compatible con broncoceles. Opacidad en mosaico difuso, con menor número de estructuras vasculares en las áreas hipodensas. No han aparecido nódulos sospechosos. Superficies pleurales y pericardio sin alteraciones. Dilatación del VD y engrosamiento todo de la pared del VI. Persiste el aumento de calibre de la arteria pulmonar hasta 30 mm. Calcificaciones parietales en el arco aórtico y en la aorta descendente. No se observan linfonodos mediastínicos aumentados de tamaño. Linfonodos hiliares y mediastínicos calcificados. Calcificaciones mamarias a derecha sin cambios. Nódulo en el espesor del tejido celular subcutáneo de aspecto anterior del hombro derecho, de hasta 11 mm, sin cambios significativos. Esqueleto torácico sin lesiones traumáticas ni infiltrativas evidentes. Signos de daño hepático y aerobilia, sin cambios.
IMPRESIÓN: Opacidades parcheadas en vidrio esmerilado en lóbulo medio e inferior derecho asociadas a contenido hidroaéreo en el bronquio fuente y ramas principales ipsilaterales, que pueden corresponder a focos de hemorragia alveolar. Dilatación ventricular derecha asociado a leve aumento calibre del tronco pulmonar, sugerente de sobrecarga ventricular derecha. Tubo endotraqueal en posición baja. Atelectasias cicatriciales y bronquiectasias quísticas con broncoceles endoluminales, de aspecto secuelar tuberculoso, sin cambios significativos. Resto del estudio sin cambios relevantes.